Informe de TC de tórax
Hallazgos: La aorta torácica es de calibre y trayecto conservado en todos sus segmentos, mide 34, 32 y 24 mm sus porciones ascendente, arco y descendente proximal, respectivamente. Presenta engrosamiento parietal circunferencial hasta 3 mm a nivel del arco y aorta descendente, de discreta menor cuantía y realce que en AngioTC de cuello, sin alteración significativa del tejido adiposo circundante. Aparentemente no hay compromiso inflamatorio de la aorta ascendente en este estudio no gatillado. Engrosamiento y realce parietal concéntrico del origen de la subclavia izquierda y de su tercio proximal, menor que en examen previo (previo 3,3 mm, actual 2 mm). Estos cambios determinan disminución irregular del calibre del segmento proximal de la subclavia izquierda en aproximadamente más del 50%. Prácticamente se ha resuelto el engrosamiento parietal del segmento proximal del tronco arterial braquiocefálico. Las porciones visibles de la AC común izquierda no muestran alteraciones. Tronco de la arteria pulmonar de calibre normal, mide 24 mm de diámetro. Placas ateromatosas calcificadas que no determinan estenosis significativa del arco y la aorta ascendente. Prominencia de arterias bronquiales e intercostal superior derecha hasta 2,3 mm. Corazón de tamaño normal. Relación VD/VI < 1. Calcificaciones de la válvula mitral. Linfonodos mediastínicos de tamaño normal. Superficies pleurales y pericardio sin alteraciones. Árbol traqueo-bronquial principal permeable. De engrosamiento de paredes bronquiales. Hipoinsuflación. Patrón en moisaico bilateral, con vidrio esmerilado perihiliar, inespecífico. Banda pleuropulmonar de aspecto cicatricial en el segmento superior del LII. Atelectasias lineales bibasales. No se aprecia imágenes de condensación ni nódulos sospechosos. Esqueleto torácico sin lesiones destructivas. Acentuada cifosis dorsal y disminución de altura de cuerpos vertebrales dorsales medios. Hernia hiatal por deslizamiento, con fondo y parte del cuerpo gástrico ascendidos al tórax. HALLAZGOS: Hallazgos compatibles con vasculitis de grandes vasos, con compromiso del arco aórtico, aorta descendente y del segmento proximal de la arteria subclavia izquierda, según lo descrito, de leve menor cuantía. Ateromatosis aortica calcificada. Hernia hiatal por deslizamiento.